Informe de TC de tórax
Hallazgos: Árbol tráqueo-bronquial principal permeable. No observo focos de condensación. No observo nódulos pulmonares sospechosos. Leve enfisema centroacinar de predominio en lóbulos superiores. Superficie pleural y pericárdica sin alteraciones. Corazón de tamaño normal. Grandes vasos mediastínicos de calibre y trayecto conservado. Placas calcificadas aórticas. No observo linfonodos mediastínicos aumentados de tamaño. Nódulos hipodensos tiroideos derechos de hasta 12 mm. Esqueleto torácico sin lesiones infiltrativas evidentes.
Impresión: Leve enfisema pulmonar. Ateromatosis aórtica. Nódulos tiroideos derechos.